Hallazgos: Árbol tráqueo-bronquial principal permeable. Pulmones sin imágenes de condensación. Fenómenos atelectásicos en el lóbulo inferior derecho. No se observa derrame pleural. Corazón de tamaño normal. Grandes vasos mediastínicos de trayecto y calibre normales. No se observa linfonodos mediastínicos aumentados de tamaño. Esqueleto torácico sin lesiones.
Impresión: Examen sin hallazgos patológicos.